Informe de TC de tórax
Hallazgos: Corazón y grandes vasos del mediastino de calibre y trayecto normal. No observo adenopatías mediastínicas. No se demostró alteraciones de la pleura, ni pericardio. Vía aérea central permeable. Pulmones insuflados, no se demostró masas pulmonares. Pequeño foco de fibrosis posicional del lóbulo inferior derecho en relación a osteofitos.
Impresión diagnóstica: Sin hallazgos de significado patológico específico.